Tomografía computada de tórax
Hallazgos: Vía aérea: sin alteraciones. La pared posterior de la traquea se observa cóncava lo que indica que parte del examen se obtuvo con el paciente en espiración. Pulmón: enfermedad difusa caracterizada por opacidades reticulares, bronquiectasias por tracción y panal de distribución periférica. Vidrio esmerilado de distribución central y periférica. Mediastino: Aorta con escasas placas calcificadas. Arteria pulmonar de calibre normal. Vena cava permeable. Adenopatías aortopulmonares y paratraqueales, de hasta 3 cm de diámetro. Cámaras cardiacas de tamaño normal. Pared y pleura: sin alteraciones. Nódulo de 7 mm en el lóbulo tiroideo derecho. Aumento de grosor de la glándula SSRR izquierda.
Impresión: Enfermedad pulmonar difusa con elementos de fibrosis (posiblemente UIP). El vidrio esmerilado puede corresponder a un cuadro agudo sobreagregado (infección / exacerbación de su UIP ) o solo a hipoinsuflación pulmonar (pared posterior de la traquea cóncava). Adenopatías hiliares y mediastínicas.